Antecedentes clínicos de bronquiectasias por TBC. Se dispone de tomografía computada previa de 2015 para comparar. Hallazgos. Persisten bandas pleuroparenquimatosas asociado a atelectasias crónicas y bronquiectasias en ambos lóbulos superiores, mayor a derecha y en segmento superior del lóbulo inferior izquierdo. No evidencian variación respecto al control previo. Rellene bronquiolar distal asociado. Mosaico perfusión segmentario pulmonar bilateral. Granulomas calcificados pulmonares bilaterales, sin cambios. No se han agregado lesiones nodulares pulmonares ni áreas de condensación. Retracción traqueal, esofágica y mediastínica hacia la derecha, determinando leve divertículo esófago medio. No ha variado respecto del control previo. No se observa derrame pleural. Pequeña calcificación pleural aislada reborde mediastínico cardíaco izquierdo, sin cambios. Corazón de tamaño normal. Leve engrosamiento pericárdico anterior del VD adherido al esternón no calcificado de 4 mm, sin variación. No se observa derrame pericárdico. Arteria pulmonar de calibre conservado. Aorta de calibre y trayecto normal, con placa ateroma calcificadas. Troncos vasculares supraaórticos de calibres normales. No se han agregado adenopatías en mediastino. No se observan lesiones óseas.

Impresión:
Bandas pleuroparenquimatosas asociado a bronquiectasias y atelectasias crónicas bilaterales, mayor a derecha, de carácter cicatricial. Signos de bronquiolitis constrictiva bilateral. Leve engrosamiento focal pericárdico anterior. No hay variación significativa respecto del control tomográfico previo.